HALLAZGOS:
Árbol tráqueo-bronquial principal permeable. Grandes vasos mediastínicos de trayecto y calibre normal. Pulmones bien insuflados, sin imágenes de condensación. Pequeños nodulos adosados a la superficie pleural con aspecto de linfonodos intrapulmonares. Nódulo solido de 6 mm en el segmento basal lateral del LID. Nódulo solido de 8 mm en el segmento basal anteromedial del LII Nódulo solido de 6 mm en el segmento superior del LII Nódulo solido de 4 mm en el segmento anterior del LSI. No se observa derrame pleural. No se observa linfonodos mediastínicos aumentados de tamaño. Adenopatias hiliares derechas de 17 mm de diámetro la mayor. Corazón de tamaño normal.

IMPRESIÓN:
Nódulos pulmonares bilaterales, de aspecto indeterminado. Adenopatias hiliares derechas.